Tomografía computada de tórax
Descripción de hallazgos: Árbol tráqueo-bronquial principal permeable. Grandes vasos mediastínicos de trayecto y calibre normal. Como variante anatómica se observa emergencia de la arteria carótida primitiva izquierda desde el tronco arterial braquiocefálico derecho. Aorta con calcificaciones parietales. Pulmones bien insuflados, sin sombras de condensación. Nódulo de 3 mm de diámetro en segmento apical del lóbulo superior derecho. Nódulo de 4 mm de diámetro en el segmento anterior del lobulo superior derecho. Nódulo periférico de 7 mm en el segmento basal lateral del lobulo inferior derecho. Nódulo calcificado de 2 mm en el segmento basal anterior del lobulo inferior derecho. No se observa derrame pleural. Se observa linfonodo pretraqueal de 11 mm de diámetro y otro subcarinal de 10 mm de diámetro. Corazón de tamaño normal. Calcificaciones en el anillo de la válvula mitral y arterias coronarias. Discreto aumento de tamaño de la glándula tiroidea, con algunos nódulos y calcificaciones en su espesor.
Impresión: Pequeños nódulos pulmonares de naturaleza indeterminada. Ateromatosis calcica aortica y coronaria. Bocio multinodular.